Tomografía computada de tórax

Descripción de hallazgos:
Cambios postquirúrgicos de disección aórtica tipo A operada, mediante reemplazo de aorta ascendente con prótesis valvulada. No identifico áreas de filtración ni dehiscencias. Leve menor diámetro del arco aórtico que a nivel distal mide aproximadamente 40 mm (previo 42 mm), resto de los segmentos de magnitudes similares. Flap de disección desde cayado aórtico con lumen falso permeable y con flujo lento, que se extiende a los vasos supraaórticos, en particular, persiste lumen falso permeable de arteria subclavia izquierda. Medidas de la aorta: Segmento Medida (mm) Anillo valvular aórtico 26 Porción sinusal 33 Unión sino-tubular 32 Aorta ascendente proximal 31 Aorta ascendente distal 32 Arco aórtico transverso 37 Arco aórtico distal 40 Istmo 35 Aorta descendente 32 Aorta infradiafragmática 30 Aorta a la altura del tronco celíaco 28 Aorta a la altura de la arteria mesentérica superior 25 Aorta a la altura de las arterias renales 24 Aorta infrarrenal 24 Tronco de la arteria pulmonar de 26 mm de diámetro. Pequeño pseudoaneurisma de 20 mm de la arteria subclavia derecha con clips vasculares en su porción distal, de leve menor tamaño respecto a estudio previo. Corazón de tamaño levemente aumentado a expensas del ventrículo izquierdo. Linfonodos mediastínicos de tamaño normal. Superficies pleurales y pericardio sin alteraciones. Árbol traqueo-bronquial principal permeable. Pulmones adecuadamente insuflados, sin imágenes de condensación ni nódulos. Pequeña banda atelectásica basal izquierda. Esqueleto torácico sin lesiones. Alambres de sutura de esternotomía en línea media, continuos.

Impresión:
Cambios postquirúrgicos de disección aórtica tipo A operada, con prótesis valvular, sin signos de complicacion. Flap de disección que se extiende hacia los vasos supraaórticos, sin cambios significativos en la morfología o el calibre respecto a estudio previo. Persiste pequeño pseudoaneurisma de la arteria subclavia derecha, leve menor tamaño.